Informe de TC de tórax

Descripción de hallazgos:
Examen técnicamente adecuado, con buena opacificación de la arteria pulmonar y hasta sus ramas segmentarias. No se observan defectos de llene categóricos en el árbol arterial pulmonar compatibles con trombos. Tronco de la arteria pulmonar de 25 mm de diámetro. Cámaras cardiacas de tamaño conservado, con relación VD/VI < 1. Calcificaciones coronarias. Aorta torácica de calibre conservado con algunas placas ateromatosas mixtas. Adenopatías paraaórticas, subaórticas, paratraqueales bilaterales, subcarinales e hiliares bilaterales de hasta 12 mm. Adenopatía en cadena mamaria interna derecha de 5 mm. Superficies pleurales y pericardio sin alteraciones. Árbol traqueo-bronquial principal permeable. Extensas imágenes de condensación y opacidades en vidrio esmerilado asociado a engrosamiento septal, con patrón en empedrado, que comprometen todos los segmentos pulmonares. Imágenes quísticas aéreas subpleurales basales derechas de hasta 10 mm, inespecíficas. Esqueleto torácico sin lesiones infiltrativas evidentes. Leve acuñamiento anterior del cuerpo vertebral de T11. Pequeña hernia hiatal por deslizamiento.

Impresión:
Estudio sin signos de tromboembolismo pulmonar. Hallazgos compatibles con neumonía COVID-19 ya conocida. Adenopatías mediastínicas, hiliares y en cadena mamaria interna derecha. Ateromatosis aórtica y coronaria.